Informe de TC de tórax
Hallazgos: Examen técnicamente adecuado, con buena opacificación de la arteria pulmonar y sus ramas. No se observan defectos de llene en el árbol arterial pulmonar compatibles con trombos. Tronco de la arteria pulmonar de 27 mm de diámetro. Resto de los grandes vasos mediastínicos también de calibre normal, con ateromatosis calcificada aórtica y de vasos supraaórticos. Cámaras cardiacas de tamaño conservado, con relación VD/VI < 1. Ateromatosis coronaria y escasas calcificaciones en anillo valvular aórtico. No observo derrame pericárdico. Adenopatías hiliares bilaterales, paratraqueales superiores e inferiores bilaterales, subcarinales, supraclaviculares bilaterales y cervical posterior derecha de hasta 21 mm. No se observan linfonodos mediastínicos aumentados de tamaño. Atelectasias prácticamente completa del lóbulo inferior derecho y parciales de los lóbulos superior derecho, lóbulo medio y lóbulo inferior izquierdo. Vía aérea central permeable con secreciones en tráquea. Pulmones poco insuflados. Múltiples nódulos pulmonares sólidos de distribución aleatoria en todos los lóbulos pulmonares de hasta 22 mm, predominantes en lóbulo superior derecho. Focos de condensación en ambos lóbulos inferiores mayor a derecha. Vidrio esmerilado difuso con engrosamiento septal nodular de predominio periférico. Enfisema paraseptal sustancial de predominio en lóbulos superiores con bulas de hasta 14 mm. Derrame pleural derecho de severa cuantía y derrame pleural izquierdo de moderada cuantía, sin signos de loculación. Engrosamiento pleural difuso y de contornos nodulares. Esqueleto torácico sin lesiones óseas de aspecto agresivo.
Impresión diagnóstica: Examen sin evidencias de tromboembolismo pulmonar. Múltiples nódulos sólidos pulmonares de distribución aleatoria compatible con diseminación hematógena, de aspecto neoplásico asociado a engrosamiento pleural nodular y engrosamiento septal nodular sugerente de lingangitis carcinomatosa. Focos de condensación bibasales y vidrio esmerilado difuso, inespecificos. Severo derrame pleural derecho y moderado a izquierda, sin signos de loculacion. Enfisema para septal sustancial. Ateromatosis aortocoronaria y de vasos supraaórticos.